TC de tórax

Hallazgos:
Vía aérea central permeable. Nódulo subsólido de 4 mm en el segmento apicoposterior de lóbulo superior izquierdo (imagen 56). Nódulo sólido poligonal de 3 mm pericisural derecho (imagen 110) sugerente de linfonodo intrapulmonar. nódulo calcificado de 2 mm pericisural derecho, benigno (imagen 153). No se observan observa focos de condensación. Superficies pleurales sin alteraciones. Corazón de tamaño normal, sin derrame pericárdico. Grandes vasos mediastínicos de trayecto y calibre normales. Calcificaciones parietales en arco aórtico. No se observan adenopatías mediastínicas. Nódulo tiroideo con calcificación periférica de 8 mm paraístmico derecho. No se observan lesiones óseas de aspecto agresivo. Cambios degenerativos de la columna dorsal.

Impresión:
Pequeño nódulo en vidrio esmerilado en el lóbulo superior izquierdo, sin indicación de seguimiento. Leve ateromatosis aórtica. Nódulo tiroideo.